TC de tórax

Antecedentes clínicos:
Neoplasia de páncreas. Control.

Descripción de hallazgos:
Tráquea y bronquios permeables. No se observan focos de condensación. Nódulo subpleural de 3 mm en el lóbulo medio, sin cambios. Nódulo de 5 mm en el lóbulo inferior derecho, subpleural (imagen 196), también sin variaciones. No se observa derrame pleural. Aorta torácica y arteria pulmonar de calibre conservado. Corazón de tamaño normal. No se observan adenopatías hiliares o mediastínicas. Linfonodos cervicales inferiores y axilares normales. Estructura ósea sin lesiones destructivas o infiltrativas.

Impresión diagnóstica:
Pequeños nódulos pulmonares inespecíficos, sin cambios.